TC de tórax
Descripción de hallazgos: Nódulo de 4,7 cm de diámetro en el lóbulo tiroideo izquierdo. Provoca una leve impresión sobre la pared lateral de la tráquea. No se observa nódulos pulmonares. Escasas imágenes de enfisema centrolubillar en ambos pulmones principalmente en los lóbulos superiores. Estructuras vasculares mediastínicas sin alteraciones salvo algunas placas calcificadas en las paredes aórticas. No se observa linfonodos mediastínicos aumentados de tamaño. Cámaras cardiacas de tamaño normal. Calcificaciones en arterias coronarias. Hipoplasia del 3° costilla izquierda.
Impresión: Nódulo tiroideo. Ateromatosis cálcica aórtica y coronaria.